INFORME DE TC DE TÓRAX

DESCRIPCIÓN DE HALLAZGOS:
Se obtuvo buena representación del tronco y las ramas de la arteria pulmonar. No se observan defectos de llenado sugerentes de trombos. Calibre del tronco de la arteria pulmonar alcanza 2,7 cm. La relación entre el diámetro del ventrículo derecho y el ventrículo izquierdo es menor a 1. No se observa derrame pericárdico ni derrame pleural. A nivel del parénquima pulmonar no observo focos de condensación. En cortes mas caudales de abdomen se observa dilatación de la vía biliar intra y extra hepática, asociada a aerobilia, alcanzando esta ultima hasta 14 mms. existe en coledoco intrapancreático una dilatacion mas prominente de hasta 22 mm., con contenido mas denso que el resto de la via biliar (pudiera corresponder a a un calculo o barro biliar). En region de bulbo duodenal se observa un intimo contacto entre via biliar (área que pudiera corresponder a cistico remanente, vesicula o bien via biliar) y duodeno En region vesicular se observa calcificaciones sin vesicula evidente.

IMPRESIÓN:
Examen sin evidencias de Tromboembolismo pulmonar. Dilatación de la vía biliar intra y extra hepática de moderada - severa cuantia, asociado a aerobilia, que pudiera estar en el contexto de fístula bilio digestiva, asociado a dilatacion focal de coledoco distal, se sugiere estudio dirigido con Colangio resonancia magnética. Los hallazgos descritos a nivel vesicular pudieran corresponder a una vesicula escleroatrofica.